TC DE TÓRAX
HALLAZGOS: Suturas metálicas de esternotomía. Tráquea y bronquios principales de calibre conservado y permeables. Aorta, tronco de arteria pulmonar y vasos supraaórticos de calibre conservado. Calcificaciones en arco aórtico, arterias coronarias y pericardio. Engrosamiento significativo del pericardio No se observan linfonodos mediastínicos aumentados de tamaño. Esófago torácico sin alteraciones. Corazón de tamaño normal. Pulmones de adecuada densidad. Persiste nódulo en vidrio esmerilado de 7 mm en el lóbulo inferior izquierdo. Pequeñas imágenes lineales de aspecto residual en el segmento superior del lóbulo inferior derecho. Pequeño nódulo de 4 mm calcificado, en el segmento anterior del lóbulo superior derecho. No se observan condensaciones. No se observa derrame pleural ni neumotórax.
IMPRESIÓN: Nódulo en vidrio esmerilado persistente en el lóbulo inferior izquierdo, sospechoso de lesión neoplásica Ateromatosis aórtica, arterias coronarias y pericardio. Significativo engrosamiento pericardico